TC de tórax
Hallazgos: Examen técnicamente adecuado, con buena opacificación de la arteria pulmonar y sus ramas. Aparece un defecto de llene central en rama subsegmentaria basal posterior derecha, compatible con trombo agudo. Tronco de la arteria pulmonar de 31 mm de diámetro. Leve dilatación de arterias bronquiales. Cámaras cardiacas de tamaño conservado, con relación VD/VI < 1. Vía aérea central permeable con pulmones poco insuflados. En el parénquima pulmonar han progresado en extensión y densidad el vidrio esmerilado difuso, actualmente predominan focos de condensación extensos en todo los segmentos pulmonares. Resto sin variaciones.
Impresión diagnóstica: Tromboembolismo pulmonar subsegmentario agudo en contexto de COVID, sin signos de sobrecarga de cavidades derechas. Progresión en extensión y densidad de neumonía multifocal, actualmente con predominio de extensos foco de condensación.